HALLAZGOS: Vía aérea principal permeable. Ascenso diafragmático derecho. Condensación y atelectasia completa del lóbulo inferior derecho, lóbulo medio y segmento posterior del lóbulo superior derecho, con un área de contorno nodular en el segmento posterior del LSD. Bandas atelectásicas en segmentos superior y basal posterior del lóbulo inferior izquierdo. Leve enfisema centrolobulillar en lóbulos superiores. Derrame pleural derecho de moderada cuantía, con contornos convexos en la región superior y un lóculo hacia anterior en el lóbulo medio. Dilatación de la aorta ascendente, mide hasta 44 mm. El arco aórtico también presenta una dilatación sacular en su aspecto lateral izquierdo, donde alcanza un diámetro de 50 mm. Ateromatosis cálcica de aorta, ramas supraaórticas y coronarias. Calcificaciones en anillo valvular aórtico. El tronco de la arteria pulmonar mide 34mm, asociado a aumento de calibre de los vasos arteriales pulmonares. Corazón levemente aumentado de tamaño. Pericardio sin alteraciones. No se observan linfonodos mediastínicos mayores de 10 mm, algunos presentan calcificaciones. Imágenes quísticas renales derechas, la mayor de 44 mm. Aumento de tamaño difuso de glándula tiroides. Cambios degenerativos en columna cérvico-dorsal.
IMPRESIÓN DIAGNÓSTICA: Condensación y atelectasia del LID, LM, segmento posterior del LSD. Moderado derrame pleural derecho loculado. Dilatación de aorta ascendente y arco aórtico. Aumento de calibre de la arteria pulmonar. Enfisema pulmonar. Ateromatosis cálcica aorto-coronaria. Bocio difuso. Quistes renales derechos.